TC DE TÓRAX

HALLAZGOS:
Árbol traqueo-bronquial principal permeable. Pulmones adecuadamente insuflados, sin imágenes de condensación. En el segmento superior del lóbulo inferior derecho se observa dos nódulos, uno subpleural de 6.5 mm (Imagen 89) y otro nódulo de 4 mm (Imagen 93). En el segmento lateral del mismo lóbulo se observa un nódulo sólido subpleural de 4 mm (Imagen 111). En el lóbulo inferior izquierdo, en el segmento basal posterior se identifica dos nódulos, uno de 4 mm (Imagen 132) y uno de 5 mm, subpleural ((Imagen 107). En el segmento basal lateral del mismo lóbulo, se identifica dos nódulos de 4 mm respectivamente (Imágenes 134 y 123). Banda atelectásica en el lóbulo inferior derecho. Superficies pleurales y pericardio sin alteraciones. Corazón de tamaño normal. Grandes vasos mediastínicos de trayecto y calibre normales. Aorta torácica con placas de ateroma mixtas. No se observa linfonodos mediastínicos aumentados de tamaño. Aislado linfonodo hiliar derecho prominente, mide 7 mm en su eje menor, inespecífico. Esqueleto torácico sin lesiones traumáticas ni infiltrativas evidentes. Cambios degenerativos de la columna dorso-lumbar.

IMPRESIÓN:
Nódulos pulmonares en ambos lóbulos inferiores, de naturaleza indeterminada. Ateromatosis aórtica.